Informe de TC de tórax

Descripción de hallazgos:
Árbol traqueo-bronquial principal permeable. Los múltiples nódulos sólidos pulmonares presentan estabilidad en el número y tamaño respecto al estudio previo. A modo de ejemplo, los de mayor tamaño ubicados en el LSD actualmente forman un conglomerado de hasta 47 mm (imagen 93); en el LSI mide 25 mm (imagen 120); en el LID de mide 27 mm (imagen 192); y en el LII mide 25 mm (imagen 204). No se observan focos de condensación. Enfisema paraseptal apical leve. Suturas bilaterales. No se observa derrame pleural ni neumotórax. Corazón de tamaño normal, sin derrame pericárdico. Se observan al menos 3 nódulos pulmonares que contactan la superficie pericárdica a izquierda. Grandes vasos mediastínicos de calibre y trayecto normales. No se identifican linfonodos mediastínicos ni axilares aumentados de tamaño. No se observan lesiones óseas infiltrativas. Discreta disminución de altura de la plataforma superior del cuerpo vertebral D6. Pequeña hernia hiatal con ascenso del cardias.

Impresión:
Estabilidad de los nódulos pulmonares bilaterales. Resto del estudio sin variaciones significativas.